TC de tórax
Hallazgos: Árbol traqueo-bronquial principal permeable. No se identifican imágenes de condensación. Opacidades de aspecto atelectásico en língula, lóbulo medio y segmento basal anterior del lóbulo inferior derecho. Pequeño nódulo pulmonar sólido de 3 mm en lóbulo medio (imagen 156). Nódulo calcificado en lóbulo inferior izquierdo. No se observan otros nódulos pulmonares mayores de 3 mm. Escaso retículo y opacidad en vidrio esmerilado subpleural en lóbulos inferiores, inespecífico. Pericardio sin alteraciones. No se observa derrame pleural. Grandes vasos mediastínicos permeables y de calibre normal. Placas ateromatosas hipodensas parcialmente calcificadas en aorta y en la arteria subclavia izquierda. Corazón de tamaño normal con signos de engrosamiento parietal del VI. Calcificaciones en vasos coronarios y en el plano del anillo aórtico. No se identifican linfonodos mediastínicos ni axilares aumentados de tamaño. Esqueleto torácico sin lesiones infiltrativas evidentes. Secuela de fractura en 3º arco costal anterior derecho. Leve dilatación dilatación esofágica.
Impresión: Escaso retículo subpleural en lóbulos inferiores, inespecífico. Pequeño nódulo sólido derecho de naturaleza indeterminada. Ateromatosis aortocoronaria y de vasos supraaórticos.